TOMOGRAFÍA COMPUTADA DE TÓRAX
HALLAZGOS: Tráquea y bronquios permeables y de calibre normal. En el parénquima pulmonar persiste el patrón en mosaico sin variaciones al comparar con estudio anterior. No se han agregado focos de condensación ni nódulos. Grandes vasos de configuración y calibre normal. Placas calcificadas en la pared aórtica. Corazón de tamaño normal. Linfonodos mediastínicos sin alteración.
IMPRESIÓN: Examen sin cambios al comparar con estudio anterior.